Hallazgos: Arbol tráqueo bronquial principal permeable. Foco de condensación y atelectasia de todos los segmentos del lóbulo inferior derecho y parcial en el segmento lateral del lóbulo medio. Pequeños nódulos centrolobulillares periféricos en el segmento posterior del lóbulo superior derecho y en el segmento lateral del lóbulo medio, de hasta 7 mm. Engrosamiento liso de septos interlobulillares en el lóbulo medio. A izquierda no se observa foco de condensación ni nódulos de aspecto sospechoso. Moderado derrame pleural derecho, con densidad de líquido, con contornos convexos. Vasos mediastínicos de calibre normal. Placas ateromatosas aórticas y coronarias. Leve aumento de tamaño de las cámaras cardíacas. No se observa derrame pericárdico. Linfonodos mediastínicos de tamaño conservado. Hemangioma de los cuerpos vertebrales T6 y T12 e imagen nodular hipodensa en cuerpo vertebral T1, de aspecto no agresivo. Quistes renales izquierdos.
Impresión: Foco de condensación y atelectasia del lóbulo inferior derecho y parcial del lóbulo medio asociado a moderado derrame pleural con signos de loculación. Pequeños nódulos pulmonares derechos, inespecíficos, posiblemente de origen inflamatorio. Cardiomegalia leve.